Informe de TC de tórax
Hallazgos: Vía aérea central permeable, con tubo traqueal a 39 mm de la carina, levemente apoyado en la pared izquierda. Foco de condensación y atelectasia parcial en el LID, de similar cuantía que en examen anterior. Atelectasia parcial basal izquierda. Se ha definido un foco de relleno de la nodular de 18 mm en el segmento apical del lóbulo superior derecho y otro periférico más pequeño en el LSI. Opacidades en vidrio esmerilado pulmonares bilaterales asociados a engrosamiento septal, especialmente en los lóbulos superiores, en mayor cantidad que el examen anterior. Han aparecido algunos nódulos y micronódulos centrolobulillares especialmente en lóbulos superiores y LM. Derrame pleural bilateral, laminar a derecha y leve a izquierda, de similares características que el examen anterior. No se observa neumotórax. Grandes vasos mediastínicos permeables y de calibre conservado. Corazón de tamaño normal. Linfonodos mediastínicos de tamaño normal, sin cambios. Tres catéteres venosos centrales, dos derechos y uno izquierdo, con extremos inferiores en vena cava superior y aurícula derecha. Severa cantidad de líquido peritoneal, de similar cuantía que en examen anterior. Esqueleto torácico sin lesiones destructivas.
Impresión: Compromiso pulmonar multifocal de probable origen inflamatorio infeccioso, de leve mayor cuantía que en examen previo. Derrame pleural bilateral, mayor a izquierda de similares características que en examen anterior.